Informe de TC de tórax
Hallazgos: Examen técnicamente adecuado, con buena opacificación de la arteria pulmonar y sus ramas principales. No se observan defectos de llene en el árbol arterial pulmonar compatibles con trombos. Tronco de la arteria pulmonar de 24 mm de diámetro. Cámaras cardiacas de tamaño conservado, con relación VD/VI < 1. No hay derrame pericárdico. Grandes vasos mediastínicos sin alteraciones. Catéter venoso central yugular derecho con extremo distal insinuado en aurícula derecha. Severo hidroneumotórax derecho, con contenido aéreo dentro del componente líquido. Leve derrame pleural izquierdo. Atelectasia y signos de relleno alveolar en lobulo inferior derecho, lóbulo medio, segmento posterior del lóbulo superior derecho y atelectasias en segmentos basal posterior y basal lateral del lóbulo inferior izquierdo. Moderado hidroneumomediastino. Imágenes sugerentes de colecciones hidroaéreas en mediastino posterior en relación a ascenso gástrico, con aparente punto de filtración en anastomosis proximal, la de mayor tamaño alcanza diámetro transverso de aproximadamente 24mm. Planos de sutura distal intra abdominal sin evidencia de filtración en este estudio. Severo enfisema de las partes blandas cervicales, toráxicas y dorsales bilaterales. Mederada cantidad de líquido en partes blandas periescapulares. No se observa linfonodos mediastínicos aumentados de tamaño. Árbol traqueo-bronquial principal permeable. Clip quirúrgico en relación a aorta descendente. Contenido hiperdenso en colon, correspondientes a uso de medio de contraste en estudio previo. Esqueleto torácico sin lesiones traumáticas ni infiltrativas evidentes.
Impresión diagnóstica: Examen sin evidencias de tromboembolismo pulmonar. Moderado hidroneumomediastino.Hallazgos sugerentes de colecciones hidroaéreas en mediastino posterior, en relación a ascenso gástrico, con posible punto de filtración en anastomosis proximal. Severo hidroneumotórax derecho con contenido aéreo en el componente líquido, lo que puede estar en el contexto de tabicación o infección. Severo enfisema de partes blandas.